Tomografía computada de tórax

Hallazgos:
Moderado enfisema centroacinar y paraseptal apical bilateral sin cambios. Leve disminución de tamaño de la condensación cavitada en el segmento apical del LSD, la cavidad en su interior actualmente mide 50 mm de diámetro (previo 60 mm), presenta contenido aéreo comunicada al bronquio apical para el lóbulo superior derecho, sin poder determinar el efecto sobre las estructuras vasculares en este estudio sin contraste. Persiste el severo engrosamiento bronquial de todo el lóbulo superior, asociado a engrosamiento septal liso interlobulillar. Han disminuido parcialmente los focos de vidrio esmerilado. Disminución de tamaño de los focos de condensación nodulares descritos en los segmentos anterior del LSD y en la periferia del lóbulo inferior izquierdo. Nódulos pulmonares bilaterales con escasa disminución de tamaño, dentro de los que destacan el nódulo lingular de 8 mm (imagen 241; previo 9 mm) y el del segmento superior del lóbulo inferior derecho de 13 mm (imagen 175; previo 15 mm), éste último sin cavitación actual. Moderado derrame pleural bilateral, que ha aumentado respecto a estudio previo, y signos de estar loculado a izquierda. Corazón de tamaño normal. Pericardio sin alteraciones. Ateromatosis calcificada de las arterias coronarias. Catéter venoso yugular derecho con extremo distal en vena cava inferior. Placas de ateroma calcificadas en el origen de la arteria subclavia izquierda, segmento proximal de la subclavia derecha y aorta descendente. Se mantiene sin cambios pequeña adenopatía retrotraqueal de 8 mm, inespecífica. Esqueleto torácico sin lesiones infiltrativas evidentes. Secuelas traumáticas en los arcos costales 2º y 3º anteriores derechos. De edema difuso del tejido celular subcutáneo y planos adiposo viscerales.

Impresión:
Leve disminución de tamaño de la condensación parcial cavitada del lóbulo superior derecho. Focos de condensación en el lóbulo inferior izquierdo de menor tamaño que en estudio previo. Nódulos pulmonares bilaterales, de naturaleza indeterminada, sin cavitación actual ni cambios de tamaño significativos. Moderado derrame pleural bilateral, loculado a izquierda, de mayor cuantía que en examen anterior. Moderado enfisema pulmonar bilateral sin cambios. Ateromatosis cálcica aorto-coronaria. Edema generalizado.